TC DE TÓRAX
HALLAZGOS: Árbol traqueo-bronquial principal permeable. No se observan imágenes de condensación. Opacidades lineales reticulares periféricas de predominio basal posterior, sin cambios con respecto a estudio previo. Pequeños nódulos en el segmento basal medial del lóbulo inferior derecho de 3mm (imagen 200) y en el segmento basal posterior del lóbulo inferior izquierdo de 4 mm (imagen 193), sin cambios con respecto a estudio previo. Superficies pleurales y pericardio sin alteraciones. Corazón de tamaño normal. Grandes vasos mediastínicos de trayecto normal. Placas de ateromas calcificadas parietales aórticas, persiste placa hipodensa de superficie levemente irregular a nivel el arco. Linfonodos mediastinicos de tamaño normal. Hernia hiatal por deslizamiento. Fracturas con signos de consolidación ósea del cuarto y quinto arcos costales anteriores derechos.
IMPRESIÓN DIAGNÓSTICA: Pequeños nódulos pulmonares bilaterales de comportamiento benigno (estables por más de 2 años). Ateromatosis cálcica aórtica. Hernia hiatal por deslizamiento.